TOMOGRAFÍA COMPUTADA DE TÓRAX
HALLAZGOS: Vía aérea principal permeable, con imágenes sugerentes de secreciones bronquiales. No se observan imágenes de condensación ni nódulos pulmonares sospechosos. Superficies pleurales sin alteraciones. Corazón de tamaño normal. Pericardio sin alteraciones. Grandes vasos hiliares y mediastínicos de trayecto y calibre conservado. Placas de ateroma calcificadas en aorta, troncos supraaórticos y arterias coronarias. No se observan linfonodos mediastínicos aumentados de tamaño. Tiroides sin alteraciones. Lesiones degenerativas en columna torácica. Esqueleto torácico sin evidencias de lesiones infiltrativas.
IMPRESIÓN DIAGNÓSTICA: Ateromatosis aorto-coronaria y de troncos supraaórticos.